INFORME DE TC DE TÓRAX

HALLAZGOS:
Arbol tráqueo bronquial principal permeable. Pulmones hipoinsuflados. Bandas atelectásicas en ambos lóbulos inferiores. Tres nódulos en el lobulo superior derecho, uno de 2 mm. de diámetro en el segmento apical y dos de 3 mm en el segmento anterior. Nódulo de 4 mm. en el segmento lateral del lóbulo medio. Nodulo de 4 mm en el segmento medial del lobulo medio. Dos nódulos de 4 mm .de diámetro en el segmento anterior del lóbulo superior izquierdo. Nódulo de 2 mm. de diámetro en el segmento superior del lóbulo inferior izquierdo. Nódulo de 2 mm. en el segmento lingular superior. Nódulo de 4 mm. en el segmento lingular inferior. Pequeña imagen quística con contenido aéreo de 8 mm. diámetro en el lóbulo superior derecho. Las estructuras vasculares mediastínicas no presentan alteraciones salvo algunas placas calcificadas en las paredes aórticas. Cámaras cardíacas de tamaño normal. Linfonodos paracardiacos derechos .

IMPRESIÓN DIAGNÓSTICA:
Nódulos pulmonares de naturaleza indeterminada, posiblemente metástasis Ateromatosis cálcica aórtica.